Informe de TC de tórax
Descripción de hallazgos: Examen técnicamente limitado por artefactos de movimiento y falta de insuflación pulmonar adecuada, , con buena opacificación de la arteria pulmonar y sus ramas segmentarias. El tronco y las ramas principales de la arteria pulmonar no presentan defectos de llene sugerentes de trombos. No se logra visualizar defectos de llene arterial en forma categórica dado los artefactos de movimiento. Tronco de la arteria pulmonar de 26 mm de diámetro. Cámaras cardiacas de tamaño conservado, con relación VD/VI < 1. Grandes vasos mediastínicos sin alteraciones. No se observan linfonodos mediastínicos aumentados de tamaño. Superficies pleurales y pericardio sin alteraciones. Ya no se observa derrame pleural. Árbol traqueo-bronquial principal permeable. No se observan un nódulos pulmones mayores de 3mm. Esqueleto torácico sin lesiones traumáticas ni infiltrativas evidentes. Catéter venoso central en vena cava inferior. Sonda enteral avanzada hasta estómago. Leve ascitis en cortes superiores de abdomen, perihepático.
Impresión: Focos de relleno alveolar de ambos lóbulos inferiores. Examen técnicamente limitado por artefacto de movimiento que no permite visualizar ni descartar categóricamente la presencia de un trombo segmentario - subsegmentario.